Hallazgos: Árbol traqueo-bronquial principal permeable con impactación mucosa traqueal. Examen limitado por adquisición en espiración. Leve disminución de atelectasias de lóbulos inferiores y lóbulo medio, en relación estudio previo. Se ha resuelto derrame pleural laminar bilateral. Aumento de tamaño cardíaco a expensas de dilatación ventricular izquierda. No se observa derrame pericárdico. El tronco de la arteria pulmonar mide 31 mm, con una relación arteria pulmonar / aorta mayor de 1. No se observan adenopatías mediastínicas según criterio de tamaño. Adenopatía supraclavicular derecha de 13 mm y adenopatías en cadena mamaria interna izquierda de hasta 8 mm. Esqueleto torácico sin lesiones traumáticas ni infiltrativas evidentes. Sonda de nutrición enteral en esófago torácico con extremo distal en abdomen. Catéter venoso central subclavio derecho con extremo distal en vena cava superior.
Impresión diagnóstica: Leve disminución de atelectasias de lóbulos inferiores y lóbulo medio. Adenopatías supraclavicular derecha y en cadena mamaria interna izquierda.